INFORME DE TC DE TÓRAX

HALLAZGOS:
Arbol tráqueo bronquial principal permeable. Atelectasias subsegmentarias del segmento posterior del lóbulo superior derecho y del lóbulo inferior izquierdo con impactación mucosa bronquial y opacidades peribronquiales hacia LSD. Moderado enfisema de predominio centrolobulillar, con algunas bulas, la mayor de ellas en el lóbulo inferior derecho de hasta 33 mm. Opacidades reticulares periféricas bilaterales, con mayor compromiso del lóbulo medio, asociadas a bronquiectasias y bronquiolectasias por tracción, sugerentes de fibrosis. Superficies pleurales y pericardio sin alteraciones. Grandes vasos mediastínicos de calibre conservado. Algunas placas de ateroma parcialmente calcificadas en aorta. Reservorio de quimioterapia en tejido subcutáneo de hemitórax izquierdo en ubicación anterosuperior, con catéter venoso central subclavio ipsilateral con extremo distal en vena cava superior. Corazón de tamaño normal. Pequeñas calcificaciones del anillo valvular aórtico. Múltiples adenopatías cervicales y axilares bilaterales, y en mediastino en grupos prevasculares, paratraqueales, paraaórticas e hiliares con una masa subcarinal que mide 31 x 46 x 77 por conglomerado de adenopatías. Cambios degenerativos de columna dorsal. No se observan lesiones óseas agresivas en el esqueleto toráxico.

IMPRESIÓN:
Síndrome linfoproliferativo con adenopatias mediastinicas multicompartimentales, y conglomerado de adenopatías subcarinal. Adenopatias axilares bilaterales. Moderado enfisema asociado a leve fibrosis. Opacidades pulmonares en LSD, posiblemente de naturaleza inflamatoria. Leve ateromatosis cálcica aórtica.